Informe de TC de tórax

Hallazgos:
Fractura oblicua de cuerpo esternal y el manubrio esternal no desplazada. Fractura 1° y 9° costillas izquierdas y de 4° a 7° costilla derecha, sin desplazamiento significativo. Leve neumotórax derecho. Aumento de densidad perilesional esternal hacia anterior y en el mediastino, sin evidencias de colecciones ni sangramiento activo. Leve enfisema subcutáneo derecho Árbol tráqueo-bronquial principal permeable. Grandes vasos mediastínicos de trayecto y calibre normales. Aterosclerosis aortica y coronaria. Pequeñas bandas atelectásicas bibasales. Grupo de bronquiectasias saculares en relación a un bronquiolito en bronquio subsegmentario del segmento posterior del lóbulo superior derecho. Mínimo derrame pleural bilateral. Linfonodos mediastínicos normales. Corazón de tamaño normal. Dilatación de aorta abdominal. Cálculos renales bilaterales.

Impresión:
Traumatismo de tórax. Neumotórax normotensivo derecho leve. Fracturas costales bilaterales y fractura esternal no desplazada. Enfisema subcutáneo derecho leve. Bandas atelectásicas bilaterales y derrame pleural leve bilateral. Bronquiolito en el LSD asociado a bronquiectasias saculares como hallazgo incidental. Aneurisma de aorta abdominal.